Hallazgos:
Examen técnicamente adecuado, con buena opacificación de la arteria pulmonar y sus ramas. No se observan defectos de llene en el árbol arterial pulmonar compatibles con trombos. Tronco de la arteria pulmonar de 26 mm de diámetro. Cámaras cardiacas de tamaño conservado, con relación VD/VI < 1. Pericardio sin alteraciones. No identifico derrame. Restantes grandes vasos mediastínicos de calibre normal. Leve ateromatosis de aorta ascendente y troncos supraaórticos. Linfonodos paratraqueales derechos, de tamaño normal. No identifico adenopatías. Árbol traqueo-bronquial principal permeable. Pulmones hipoinsuflados, con áreas de atrapamiento aéreo y de enfisema centrolobulillar y paraseptal, de predominio en lóbulos superiores. Atelectasias subsegmentarias bibasales, mayores a derechas. Leve derrame pleural derecho. Esqueleto torácico sin lesiones traumáticas ni infiltrativas evidentes. Leve espondilosis dorsal. Incidentalmente en los cortes superiores de abdomen, se identificadan algunos signos de daño hepático crónico asociado a esteatosis.

Impresión:
Examen sin evidencia de tromboembolismo pulmonar agudo actual. Atelectasias bibasales de predominio a derecha, asociado a leve derrame pleural ipsilateral. Enfisema pulmonar. Leve ateromatosis aórtica.